Informe de TC de tórax

Descripción de hallazgos:
Se dispone de examen previo del 17 de Julio del 2010 para comparar. Volúmenes pulmonares conservados, sin identificarse áreas de opacidades en vidrio esmerilado, así como tampoco focos de consolidación pulmonar evidentes. Nódulo de 4 mm. en LM, sin cambios. En ambas bases pulmonares se identifican fenómenos hipoventilatorios. Corazón y grandes vasos de aspecto tomográfico conservado, visualizándose pequeñas placas ateromatosas calcificadas en el cayado aórtico. No hay signos de derrame pericárdico, neumotórax ni derrame pleural. No hay cambios respecto a los quistes hepáticos múltiples previamente descritos. El resto del estudio no demuestra otros nuevos hallazgos relevantes que consignar.